TOMOGRAFÍA COMPUTADA DE TÓRAX

HALLAZGOS:
Tráquea y bronquios principales permeables y de calibre conservado. Enfermedad pulmonar difusa caracterizada por opacidades lineales y reticulares, áreas de vidrio esmerilado escasas y bronquiolectasias por tracción en regiones póstero-inferiores y periféricas de ambos pulmones, sin signos de panalización. En comparación con TC del 2011, los cambios se presentan de similar cuantía. No se visualizan focos de condensación. No se observa nódulos pulmonares. Pleura sin alteraciones. Grandes vasos de calibre conservado. Algunas placas ateromatosas calcificadas aórticas y en arterias coronarias. Corazón de tamaño conservado. Se observa un linfonodo paratraqueal inferior derecho que mide hasta 11 mm de diámetro menor sin cambios respeto al examen previo.

IMPRESIÓN:
Signos de enfermedad pulmonar intersticial difusa con patrón sugerente de NSIP. Ateromatosis aórtica y coronaria.